TC DE TÓRAX
HALLAZGOS: Opacidades en vidrio esmerilado, en parche y como nódulos centrolobulillares, bilaterales, de distribución difusa. No se observa elementos de fibrosis pulmonar. Árbol tráqueo bronquial principal permeable. Superficies pleurales y pericardio sin alteraciones. Corazón de tamaño normal. Grandes vasos mediastínicos de trayecto y calibre conservados. No se observan linfonodos mediastínicos aumentados de tamaño. Esqueleto óseo sin lesiones destructivas evidentes.
IMPRESIÓN: Focos de vidrio esmerilado, según las características descritas, hallazgos inespecíficos, sin embargo, dados los antecedentes clínicos descritos, podrían estar en contexto de una vasculitis como primera posibilidad, considerar Síndrome de Good Pasture.